Hallazgos: Aorta elongada y levemente dilatada. La aorta ascendente mide 4.6 y la aorta descendente 4 cm, medidas a nivel del tronco de la arteria pulmonar. No se observa hematoma intramural u otros hallazgos sugerentes de una disección aórtica. Arteria pulmonar de calibre conservado. Corazón aumentado de tamaño a expensas principalmente de las cavidades izquierdas. No se observan trombos en su interior. Linfonodos mediastínicos levemente aumentados de tamaño de hasta 12 mm de diámetro. Tráquea y bronquios principales permeables. En el parénquima se observan múltiples septos engrosados de pared lisa y engrosamiento peribronquial. Leve derrame pleural bilateral. En el abdomen se observan quistes renales de aspecto simple.
Impresión: Examen negativo para disección aórtica. Leve dilatación de aorta ascendente. Cardiomegalia. Hallazgos compatibles con edema pulmonar intersticial.